Informe de TC de tórax

Hallazgos:
Árbol traqueo-bronquial principal permeable. Pulmones sin imágenes de condensación. No han aparecido nuevas nódulos. Ha aumentado de tamaño el nódulo pulmonar a nivel de la bifurcación del bronquio del segmento basal posterior del LII, mide 16 mm (medía 13 mm). Persiste el nódulo sólido de 3 mm de diámetro en el segmento basal anteromedial del LII (imagen 187). Superficies pleurales y pericardio sin alteraciones. Corazón de tamaño normal. Grandes vasos mediastínicos de trayecto y calibre normales. Como variante anatómica se observa arteria subclavia derecha aberrante. Adenopatías hiliares izquierdas, sin cambios respecto a estudio previo. Esqueleto torácico sin lesiones traumáticas ni infiltrativas evidentes.

Impresión diagnóstica:
Nódulo pulmonar derecho con aumento en su tamaño respecto a estudio previo.